TC de tórax
Descripción de hallazgos: Vía aérea principal permeable. Pequeños nódulos centrolobulillares en la periferia del segmento posterior del lóbulo superior derecho. No se identifican imágenes de condensación ni derrame pleural. Leve enfisema pulmonar centrolobulillar. Aorta ascendente dilatada, mide 43 mm de diámetro. Restantes grandes vasos mediastínicos de calibre y trayecto conservados. Corazón de tamaño normal. Ateromatosis calcificada de arterias coronarias. No se identifica derrame pericárdico. No se observa adenopatías mediastínicas. Fracturas antiguas costales anteriores. No se identifica lesiones infiltrativas. Glándula tiroides aumentada de tamaño.
Impresión: Pequeños nódulos centrolobulillares en el lóbulo superior derecho, que pueden ser de origen inflamatorio. Enfisema pulmonar. Dilatación de la aorta ascendente. Ateromatosis calcificada coronaria. Bocio difuso.